Hallazgos: Árbol traqueobronquial principal permeable. Engrosamiento bronquial difuso. No se identifican imágenes de condensación. No se identifican nódulos de aspecto sospechoso mayores de 3 mm. Pequeño granuloma calcificado en lóbulo medio. Superficies pleurales y pericardio sin alteraciones. Leve dilatación de la aorta ascendente, que alcanza un calibre de 42mm. Restantes segmentos de aorta torácica de calibre conservado. Tronco arterial pulmonar mide 30 mm. Vasos supraaórticos permeables, elongados. Corazón de tamaño normal. No se identifican adenopatías mediastínicas. Esqueleto torácico con múltiples lesiones escleróticas en ambas escápulas, cabezas humerales, arcos costales bilaterales y en cuerpos vertebrales multisegmentarios. Fracturas costales izquierdas antiguas. Leve dilatación esofágica.
Impresión: Múltiples lesiones en esqueleto torácico y axial y periférico, compatibles con implantes secundarios. Leve dilatación de la aorta ascendente.